Informe de TC de tórax

Antecedentes clínicos:
Sepsis de foco no precisado. Derrame pleural derecho y atelectasia basal.

Hallazgos:
Tráquea y bronquios permeables. Persiste un derrame pleural derecho moderado con engrosamiento pleural asociado, similar a los estudios anteriores. Atelectasia en el lóbulo inferior derecho. Ha aumentado el componente condensativo en el lóbulo inferior y se observan opacidades en vidrio esmerilado peribronquiales en el lóbulo superior derecho. Bandas atelectásicas subsegmentarias bilaterales. En el pulmón izquierdo se observan algunas imágenes de enfisema. Aorta torácica de trayecto y calibre conservado. Placas de ateroma gruesas y de morfología irregular. Tronco de la arteria pulmonar aumentada de calibre, mide 32 mm. Corazón de tamaño normal. No se observan adenopatías mediastínicas o hiliares. Hernia hiatal por deslizamiento. Leve cantidad de líquido en el saco herniario. Linfonodos mediastínicos levemente aumentados de tamaño. Tiroides de estructura heterogénea. Signos de hiperparatiroidismo y disminución de altura cuerpos vertebrales dorsales bajos.

Impresión:
Derrame pleural derecho moderado sin cambios. Atelectasia redonda en el lóbulo inferior derecho con evolución a mayor condensación y opacidades en vidrio esmerilado peribronquiales en el lóbulo superior que sugiere un compromiso infeccioso agregado. Aterosclerosis aórtica y coronaria. Hernia hiatal.